Hallazgos: Árbol traqueo-bronquial principal permeable. Secreciones en la tráquea. Persiste la impactación mucosa en língula. No se observa condensaciones pulmonares ni nódulos pulmonares mayores a 5 mm. Atelectasias sub-segmentarias basales izquierdas, en la língula y lóbulo medio. Banda cicatricial en lóbulo medio, sin cambios Superficies pleurales y pericardio sin alteraciones. Corazón de tamaño normal Grandes vasos mediastínicos permeables. No se observa linfonodos mayores de 10 mm en el mediastino. Espondilosis dorsal. Se ha hecho evidente una lesión osteolítica en la plataforma inferior de T9, de bordes escleróticos y también con esclerosis del resto del cuerpo vertebral. Reservorio de quimioterapia pectoral derecho, con extremo distal de catéter en vena cava superior.
Impresión: Lesión osteolítica vertebral dorsal, inespecífica, que se sugiere estudiar dirigidamente.